TC de tórax

Descripción de hallazgos:
Vía aérea central principal permeable. No se identifican imágenes de condensación ni nódulos pulmonares sospechosos. Algunas opacidades nodulares de morfología poligonal y menores de 3 mm, con aspecto de linfonodos intrapulmonares. Superficie pleural y pericardio sin alteraciones. Grandes vasos mediastínicos de calibre y trayecto conservados. Corazón de tamaño normal. No identifico adenopatías mediastínicas ni axilares. Esqueleto torácico sin lesiones agresivas evidente.

Impresión:
Estudio sin evidencia de diseminación torácica de primario conocido.